TC de tórax
Hallazgos: Examen técnicamente adecuado, con buena opacificación de la arteria pulmonar y sus ramas. Defectos de llene centrales de las ramas para los segmentos apical y anterior del lóbulo superior derecho, y basales posterior, lateral y anterior del lóbulo inferior derecho, sugerentes de trombos agudos. Leve menor calibre de vasos pulmonares subsegmentarios bilaterales. Tronco de la arteria pulmonar aumentado de calibre, mide hasta 35 mm de diámetro. Corazón aumentado de tamaño, principalmente expensas de las aurículas. Relación VD/VI > 1. El resto de los grandes vasos mediastínicos elongados y de calibre normal. Placas calcificadas marginales aortocoronaria y de troncos supraaórticos. No se logra contraste las arterias bronquiales. No se observa linfonodos mediastínicos aumentados de tamaño. Leve derrame pleural bilateral. Superficie pericárdica sin alteraciones. Árbol traqueo-bronquial principal permeable. Pulmones con patrón de atenuación en mosaico bilateral, asociado a imágenes de engrosamiento septal liso y opacidades en vidrio esmerilado de predominio bibasal. Condensación periférica del segmento basal posterior derecho. Esqueleto torácico sin lesiones infiltrativas evidentes. Tiroides de tamaño normal con un pequeño nódulo hipodenso de 5 mm a izquierda. Catéter venoso central yugular derecho con extremo insinuado en la aurícula derecha.
Impresión: Tromboembolismo pulmonar segmentario derecho de aspecto agudo, con signos de sobrecarga ventricular. Condensación pulmonar basal derecha que puede estar en contexto de infarto pulmonar. Cardiomegalia a expensas de las aurículas, asociado a aumento de calibre del tronco de la arteria pulmonar y patrón de atenuación en mosaico, sugerentes de hipertensión pulmonar. Leve derrame pleural bilateral. Ateromatosis aortocoronaria troncos supraaórticos. Nódulo tiroideo izquierdo.